INFORME DE TC DE TÓRAX

HALLAZGOS:
Arbol tráqueo bronquial principal permeable. Múltiples atelectasias subsegmentarias bilaterales y atelectasia parcial del lóbulo medio. Pequeños nódulos calcificados en el lóbulo superior y medio derecho de hasta 3 mm, compatibles con granulomas, benignos. Pequeño nódulo de 3 mm en el segmento basal lateral del lóbulo inferior izquierdo (imagen 97). No se observan condensaciones. Superficies pleurales y pericardio sin alteraciones. Corazón de tamaño normal. Grandes vasos mediastínicos de trayecto y calibre normales. Ateromatosis cálcica aórtica. Linfonodos paraesofágicos y paracardiacos derechos de hasta 7 mm. Barras y tornillos de fijación vertebrales desde T3 a T7. Nódulo calcificado de 4 mm en lóbulo tiroídeo derecho.

IMPRESIÓN DIAGNÓSTICA:
Pequeño nódulo en el lóbulo inferior izquierdo de naturaleza indeterminada. Atelectasias bilaterales. Ateromatosis aórtica.